Hallazgos: Árbol traqueo bronquial principal permeable. Persiste pequeño engrosamiento nodular en la pared anterior de la tráquea proximal de aproximadamente 6 mm y con calcio en su interior, sin cambios respecto a examen previo. No se observan imágenes de condensación. Los pequeños nódulos descritos en el examen previo (imagen 45 LSD, imagen 140 LID, imagen 100 língula, imagen 77 del LII) no presentan variaciones en su tamaño. Ha aparecido una opacidad nodular focal alargada de 15 mm en el segmento lateral del lóbulo medio. Superficies pleurales y pericárdicas sin alteraciones. Corazón de tamaño normal. Grandes vasos mediastínicos de calibre y trayecto conservado. Escasas placas calcificadas de pared aórtica, sin cambios. No se observan linfonodos mediastínicos aumentados de tamaño. Linfonodo hiliar izquierdo parcialmente calcificado. Irregularidad en la porción lateral de arcos costales anteriores bilaterales, posiblemente secuelar traumático. No se observan lesiones óseas destructivas en el esqueleto torácico.
Impresión: Opacidad nodular del lóbulo medio de reciente aparición, de naturaleza indeterminada. Pequeños nódulos pulmonares ya descritos en el examen previo, sin cambios. Ateromatosis aórtica leve.